Tomografía computada de tórax

Hallazgos:
Arbol traqueo-bronquial principal permeable, con algunas secreciones en su interior que se movilizan con la tos. Ha aparecido pequeña imagen nodular de relleno alveolar en el segmento basal posterior del lóbulo inferior izquierdo de contornos irregulares. No se observa derrame pleural. No se observa linfonodos mediastínicos ni hiliares aumentados de tamaño. Corazón y grandes vasos mediastínicos sin cambios. Se ha retirado catéter venoso central derecho. Resto sin cambios significativos.

Impresión:
Pequeña opacidad nodular de relleno alveolar basal izquierdo de probable origen inflamatorio. Resto sin cambios significativos respecto a estudio previo.